Descripción de hallazgos: Árbol traqueo-bronquial principal permeable. No se observa imágenes de condensación. Nódulo sólido de 3 mm en el segmento medial de LM (imagen 200), inespecífico, pudiera corresponder a impactación de la vía aérea distal. No se observa nódulos de morfología sospechosa. Superficies pleurales y pericardio sin alteraciones. Corazón de tamaño normal. Grandes vasos mediastínicos de trayecto y calibre normales. No se observa adenopatías, hiliares ni axilares. No se observa lesiones óseas traumáticas ni infiltrativas. Lesión hipodensa de bordes geográficos con trabeculado en su interior, en el cuero vertebral de L1, compatible con hemangioma. Pectus excavatum, con índice de Haller de 3.46. Tilt esternal de 16° hacia la derecha respecto de la horizontal. Leve incurvación escoliótica en columna dorsal superior de convexidad izquierda. Disminución difusa de la densidad hepática.
Impresión: Pectus excavatum. Esteatosis hepática difusa.